TC DE TÓRAX

HALLAZGOS:
Arbol traqueobronquial principal permeable. En el parénquima pulmonar se visualiza enfisema leve, de distribución centrolobulillar y algunas bulas, la de mayor tamaño a derecha mide 2 cm. No observo nódulos ni masas pulmonares. No observo derrame pleural. Opacidades reticulares dependientes en lóbulos inferiores, posiblemente hipoventilatorias. En el mediastino no hay evidentes adenopatías. Aorta elongada. Corazón de tamaño normal. No observo alteraciones pericárdicas.

IMPRESIÓN DIAGNÓSTICA:
No se demuestra evidencia de compromiso neoplásico intratorácico. Leve enfisema pulmonar.